INFORME DE TC DE TÓRAX
HALLAZGOS: Árbol traqueo-bronquial principal permeable. Múltiples opacidades en vidrio esmerilado, parcheadas, de distribución bilateral, asociados a un foco de condensación basal izquierdo, pueden estar en contexto inflamatorio-infeccioso. Nódulo pulmonar de 4 mm en el segmento anterior del lóbulo superior derecho. No se observa derrame pleural ni pericárdico. Corazón de tamaño normal. Tronco de la arteria pulmonar dilatado, mide 33 mm. Resto de grandes vasos mediastínicos de trayecto y calibre normales. Adenopatías subcarinales e hiliares derechas de hasta 12 mm. Esqueleto torácico sin lesiones.
IMPRESIÓN: Opacidades en vidrio esmerilado bilaterales y un foco de condensación basal izquierdo, pueden estar en contexto inflamatorio infeccioso. Adenopatías mediastínicas, posiblemente reactivas. Nódulo pulmonar derecho de naturaleza indeterminada.